Informe de TC de tórax
Hallazgos: Vía aérea principal permeable. No se observan focos de condensación. Opacidad focal alargada de 8 mm en segmento anterior del lóbulo superior derecho. No se observa derrame pleural. Grandes vasos mediastínicos de calibre conservado. Corazón de tamaño normal. Linfonodos retrocrurales de hasta 6 mm. Pequeña hernia hiatal por deslizamiento.
Impresión: Examen sin hallazgos significativos.